Tomografía computada de tórax

Hallazgos:
Examen técnicamente adecuado, con buena opacificación de la arteria pulmonar y sus ramas. Pequeño defecto de llene central en rama arterial subsegmentaria anteromedial del LII y subsegmentaria lingular inferior. Tronco de la arteria pulmonar mide 27 mm. Grandes vasos mediastínicos de trayecto y calibre normal. Leve ateromatosis aórtica. Corazón de tamaño normal. Calcificaciones coronarias. Gruesas calcificaciones en válvula mitral. No se observa derrame pericárdico. Superficies pleurales sin alteraciones. No se observa adenopatías mediastínicas. Vía aérea central permeable. Atelectasias subsegmentarias de ambos lóbulos inferiores, LM y língula. No se observa focos de condensación ni focos de vidrio esmerilado. Pequeños nódulos subpleurales derechos (imágenes 162 y 198) sugerentes de linfonodos intrapulmonares. Nódulo tiroideo derecho parcialmente calcificado de 21 mm. Disminución de la densidad hepática. No se observa lesiones óseas de aspecto agresivo. Cambios degenerativos en columna cérvico-dorsal.

Impresión:
Tromboembolismo pulmonar subsegmentario anteromedial izquierdo y lingular inferior, de aspecto agudo y sin signos de sobrecarga derecha. Sin evidencia de neumonía. Atelectasias subsegmentarias medio-inferiores. Degeneración esclerótica valvular mitral. Ateromatosis aortocoronaria. Nódulo tiroideo derecho parcialmente calcificado. Esteatosis hepática.